Hallazgos:
Árbol tráqueo bronquial principal permeable. Persiste engrosamiento nodular de la pared traqueal y bronquial, en su porción cartilaginosa, sin cambios. No se identifica imágenes de condensación. El nódulo alargado endobronquial descrito en el estudio previo en el segmento lingular inferior, ha disminuido de tamaño, actualmente mide 5 x 3 mm (Imagen 193, previo 8 x 5 mm). Opacidad nodular en vidrio esmerilado en el segmento posterior del lóbulo superior derecho, de 5 mm (Imagen 114), sin cambios significativos. Otra opacidad en vidrio esmerilado en el lóbulo medio, segmento lateral (Imagen 151) no visible en estudio previo. Superficies pleurales y pericardio sin alteraciones. Corazón de tamaño normal. Grandes vasos de calibre y trayecto habituales. No se identifica linfonodos mediastínicos aumentados de tamaño. Esqueleto torácico sin lesiones infiltrativas.

Impresión:
Nódulo lingular endobronquial de menor tamaño. Opacidades nodulares en vidrio esmerilado en el lóbulo superior derecho estable y en lóbulo medio de reciente aparición, de naturaleza indeterminada. Engrosamiento de la pared traqueal, sugerente de traqueobroncopatía osteocondroplástica sin cambios.